Informe de TC de tórax
Hallazgos: Tráquea y bronquios principales permeables. Masa solida de contornos irregulares en el núcleo del lóbulo medio de aproximadamente 35 mm de diámetro, que amputal el bronquio y arteria del segmento lateral de este lóbulo. Adenopatías hiliares derechas. Adenopatías mediastínicas ipsi y contralaterales a la lesión pulmonar (paratraqueales bilaterales, prevasculares, subcarinales). Numerosos lesiones líticas costales y vertebrales. Disminución de altura de T8 secundario a lisis ósea marcada a este nivel. Nódulo sólido para cisural en el lóbulo medio con característica de linfonodo intrapulmonar (imagen 137) Grandes vasos mediastínicos de trayecto y calibre normales. Escasas placas calcificadas en las paredes aórticas. Gruesas calcificaciones a nivel del plano valvular aórtico. No se observa derrame pleural. Corazón de tamaño normal. No se observa derrame pericárdico.
Impresión: Masa pulmonar del lóbulo medio de aspecto neoplásico. Adenopatías mediastínicas bilaterales e hiliares ipsilaterales. Lesiones óseas líticas de aspecto agresivo costales y vertebrales. Valvulopatía aórtica.